INFORME DE TC DE TÓRAX

DESCRIPCIÓN DE HALLAZGOS:
Árbol tráqueo-bronquial principal permeable. Grandes vasos mediastínicos de trayecto y calibre normal. Pulmones bien insuflados, sin sombras de condensación. Enfisema pulmonar centro lobulillar y paraseptal. Nódulo de 5 mm. en el segmento basal anterior del lóbulo inferior derecho, de menor tamaño. Resto de los nódulos sin variaciones significativas. Grandes vasos de configuración y calibre conservado. No se observa derrame pleural. No se observa linfonodos mediastínicos aumentados de tamaño. Corazón de tamaño normal. Menor tamaño de nódulo de de partes blandas de la pared torácica derecha.

IMPRESIÓN:
Control de nódulos de cáncer vesicular con disminución de nódulo del segmento basal anterio derecho. Resto del examen sin variaciones.